Tomografía computada de tórax

Hallazgos:
Árbol tráqueo-bronquial principal permeable. Pulmones bien insuflados, sin imágenes de condensación. Nodulo no sólido de 5 mm en segmento basal lateral de LII. No se observa derrame pleural. Grandes vasos mediastínicos de trayecto y calibre normal. Corazón de tamaño normal. No se observa linfonodos mediastínicos aumentados de tamaño.

Impresión diagnóstica:
Nódulo subsólido de naturaleza indeterminada. Se sugiere control en 12 meses.